Tomografía computada de tórax
Hallazgos: Tráquea y bronquios principales permeables. Consolidación del segmento basal posterior del lóbulo inferior derecho. Atelectasia pasiva basal en LII. Foco de enfisema subpleural del lóbulo inferior derecho. Derrame pleural izquierdo. Grandes vasos mediastínicos de calibre y trayecto normales, con placa de ateroma calcificadas en la aorta. Corazón de tamaño conservado. Dilatacion de la auricula izquierda. No se identifica linfonodos mediastínicos aumentados de tamaño. Adenopatías calcificadas prevasculares y pretraqueales. Sonda enteral con extremo distal infradiafragmático.
Impresión: Consolidación periferica en lóbulo inferior derecho. Derrame pleural izquierdo. Ateromatosis cálcica de la aorta.